TC DE TÓRAX

DESCRIPCIÓN DE HALLAZGOS:
Tráquea y bronquios fuentes permeables, de calibre normal. Volúmenes pulmonares disminuidos. Bronquiectasias cilíndricas y bronquiolectasias por tracción de predominio en lóbulos inferiores, asociadas a retículo subpleural y peribroncovascular bilateral que predomina hacia las bases. No se observa panalización. Tenue patrón de atenuación en mosaico y opacidades parcheadas peribroncovasculares en vidrio esmerilado. No se identifican focos de condensación. Persisten escasos nódulos sólidos de similar o menor tamaño, el mayor en lóbulo medio mide 10 mm (148). Micronódulos subpleurales bilaterales calcificados, benignos. No se observan derrame pleural ni pericárdico. Corazón de tamaño normal. Tronco de la arteria pulmonar levemente dilatado, mide 32 mm. Aorta de trayecto y calibre normal. Persisten las pequeñas adenopatías subaórtica e hiliares derechas de similar tamaño, miden hasta 12 mm. Esqueleto torácico sin lesiones destructivas. Espondilosis dorsal.

IMPRESIÓN:
Enfermedad pulmonar difusa con elementos de fibrosis, con patrón inconsistente con UIP y que no ha variado significativamente respecto a control de mayo de 2018. Considerar dentro de las posibilidades un origen secundario a colagenopatía versus neumonía por hipersensibilidad crónica. Leve dilatación de la arteria pulmonar. Adenopatías mediastínicas e hiliares derechas, sin cambios. Nódulos pulmonares estables.